INFORME DE TC DE TÓRAX
HALLAZGOS: Árbol tráqueo-bronquial principal permeable. Grandes vasos mediastínicos de trayecto y calibre normal. Pulmones bien insuflados, sin imágenes de condensación. Nódulo de 6 mm en el segmento anteromedial del lóbulo inferior izquierdo, sin cambios. No se observa aparición de nuevos nódulos. No se observa derrame pleural. No se observan linfonodos mediastínicos mayores de 10 mm. Corazón de tamaño normal.
IMPRESIÓN DIAGNÓSTICA: Control Ca Gástrico. Nódulo pulmonar izquierdo de 6 mm, sin cambios. Estudio sin evidencias de adenopatías torácicas actuales.